Hallazgos:
Vía aérea principal permeable. Derrame pleural bilateral laminar a derecha y leve a izquierda. Atelectasias y condensación parcial en los lóbulos inferiores. En segmento anterior de LSD se observan dos imágenes nodulares, de 6 mm y 4 mm. Nódulo poligonal de 6 mm en segmento anterior del lóbulo superior izquierdo. Tenues opacidades en vidrio esmerilado peribroncovasculares, mayor en el lóbulo superior derecho. Discreto engrosamiento del intersticio axial. Corazón de tamaño normal. Leve derrame pericárdico. Grandes vasos mediastínicos de calibre y trayecto normales. El tronco de la arteria pulmonar mide 27 mm y la aorta ascendente mide 32 mm. No se observan linfonodos mediastínicos de más de 10 mm en su diámetro menor. No se observan lesiones destructivas en esqueleto torácico. Algunos cambios degenerativos a nivel de la columna torácica. Catéter venoso subclavio con su extremo distal en aurícula derecha. Mínimo enfisema y aumento de volumen de las partes blandas en relación al sitio de entrada del catéter.

Impresión diagnóstica:
Derrame pleural bilateral leve, mayor a izquierda. Atelectasia y relleno alveolar bibasales. Leve derrame pericárdico. Nódulos pulmonares bilaterales de carácter indeterminado.